Informe de TC de tórax

Antecedentes:
Carcinoma escamoso de labio inferior izquierdo. No se cuenta con exámenes previos.

Hallazgos:
Vía aérea principal permeable. No se observa focos de condensación. Densidades lineales retráctiles en los lóbulos superiores, asociadas a bronquiolectasias por tracción, impactaciones mucosas y algunas calcificaciones, de aspecto secuelar. No se identifica nódulos pulmonares mayores de 5 mm. Pequeño nódulo de 2 mm en el segmento basal lateral del lóbulo inferior derecho, posiblemente impactación mucosa. No se observa derrame pleural. Grandes vasos del mediastino permeables y de calibre normal, con placas de ateroma parcialmente calcificadas parietales aórticas y en troncos supraaórticos. Corazón de tamaño normal. Calcificaciones coronarias. No se observa derrame pericárdico. No se identifica adenopatías. Linfonodos calcificados hiliares derechos. No se observa lesiones óseas destructivas. Quistes renales bilaterales.

Impresión:
Sin evidencias de diseminación secundaria. Cambios de aspecto secuelar en lóbulos superiores. Ateromatosis aortocoronaria.